Descripción de hallazgos: Examen pulmonar limitado, con artefacto por movimiento respiratorio. Tráquea y bronquios principales permeables. Ocupación del bronquio interlobar derecho por material de baja densidad compatible con secreciones. Impactación mucosa en bronquios segmentarios del lóbulo inferior izquierdo. No se observa focos de condensación. Atelectasias de los lóbulos inferiores. Enfisema centrolobulillar y paraseptal leve de los lóbulos superiores. Severo derrame pleural bilateral. Corazón de tamaño normal. Grandes vasos mediastínicos de trayecto y calibre normales. Ateromatosis cálcica del arco aórtico y aorta descendente. No se observa linfonodos mediastínicos aumentados de tamaño. Fracturas por aplastamiento y severos cambios degenerativos en columna dorsolumbar. Catéter venoso yugular derecho con extremo distal en vena cava superior.
Impresión diagnóstica: Severo derrame pleural bilateral. Atelectasias pasivas de los lóbulos inferiores, impactación mucosa bronquial en ambos lóbulos inferiores. Enfisema pulmonar. Ateromatosis cálcica aórtica. Fracturas por aplastamiento y severos cambios degenerativos en columna dorsolumbar.